TOMOGRAFÍA COMPUTADA DE TÓRAX
DESCRIPCIÓN DE HALLAZGOS: Árbol tráqueo-bronquial principal permeable. Grandes vasos mediastínicos de trayecto y calibre normal. Raíz de arteria pulmonar mide 23 mm, aorta ascendente 27 mm, aorta descendente 21 mm. Corazón de tamaño normal. Pulmones bien insuflados, se observa nódulo subpleural de 5 mm en segmento lateral de lóbulo inferior izquierdo, y nodulo de 2 mm lingular inferior. No se observa derrame pleural. No se observan linfonodos mediastínicos aumentados de tamaño.
IMPRESIÓN: Pequeños nódulos subpleurales indeterminados, pueden corresponder a linfonodos.